TC de tórax

Hallazgos:
Vía aérea principal permeable. Secreciones traqueales. Atelectasias en ambas bases pulmonares. Patrón de atenuación en mosaico bilateral. Leve engrosamiento septal interlobar. No se observa focos de condensación ni nódulos sospechosos. Enfisema centrolobulillar en trazas. Imágenes densas vasculares en ramas subsegmentarias de la arteria pulmonar bilaterales. Derrame pleural bilateral leve, mayor a derecha. Tronco arterial pulmonar y aorta torácica de calibre conservado. Corazón de tamaño normal. Pericardio sin alteraciones. No se observan linfonodos mediastínicos aumentados de tamaño. No se observan lesiones óseas destructivas en el esqueleto torácico. Aplastamiento del cuerpo vertebral de T12. Secuelas de fracturas costales anteriores derechas. Tiroides aumentada de tamaño, destaca un nódulo sólido quístico izquierdo de 44 mm de diámetro máximo, que desplaza la tráquea hacia contralateral se extiende al mediastino superior

Impresión:
Signos de congestión pulmonar. Derrame pleural bilateral leve. Enfisema pulmonar leve. Bocio nodular endotorácico.